HALLAZGOS:
En el parénquima pulmonar persisten los incontables nódulos pulmonares, compatibles con metástasis. Se definió el tamaño de tres de ellos, dos a derecha y uno a izquierda, apreciándose leve aumento de tamaño de los nódulos y se estima aproximadamente en el 9% mayor a lo visualizado en el examen previo. Aparición de derrame pleural bilateral mayor a izquierda. Grandes vasos de configuración y calibre conservado. Ateromatosis aórtica. Corazón de tamaño normal.

IMPRESIÓN DIAGNÓSTICA:
Control de metástasis pulmonares, con leve aumento de tamaño de los nódulos. Aparición de leve derrame pleural bilateral, mayor a izquierda.